HALLAZGOS:
Vía aérea central principal permeable. Pequeños traqueoceles en el aspecto posterolateral derecho, sin signos de complicación. No se identifican imágenes de condensación ni nódulos pulmonares sospechosos. Engrosamiento pleural apical bilateral de aspecto residual. Pericardio sin alteraciones. No se observa derrame pleural. Corazón de tamaño normal. Grandes vasos mediastínicos de calibre y trayecto conservados. No se identifican adenopatías mediastínicas. Esqueleto torácico sin lesiones agresivas evidentes. Nódulo tiroideo izquierdo hipodenso de 5 mm.

IMPRESIÓN DIAGNÓSTICA:
Estudios sin hallazgos patológicos significativos. Nódulo tiroideo izquierdo.